Tomografía computada de tórax

Hallazgos:
Se obtiene contraste adecuado de la arteria pulmonar y sus ramas. El tronco de la arteria pulmonar se observa de calibre en límite normal máximo. Imágenes de trombos en ramas segmentarias de todos los lóbulos pulmonares, la mayoria de ellos centrales parcialmente oclusivo, uno oclusivo en el lóbulo medio con leve dilatación de la rama arterial y uno en rama pulmonar izquierdo, periferico, adosado a la pared. Discreta dilatación del ventrículo derecho. En ambos pulmones se observa un patrón de atenuación en mosaico más evidente en los lóbulos inferiores. Calcificaciones parietales aorticas. No se observa dilatación de las arterias bronquiales. No se observa derrame pericardico.

Impresión diagnóstica:
Tromboembolia segmentaria bilateral con signos sugerentes de sobrecarga VD. Podria tratarse de un evento agudo sobreagregado a un TEP cronico, dado el hallazgo de mosaico de perfusion y un trombo de ubicación periferica.